Tomografía computada de tórax

Hallazgos:
Árbol traqueo-bronquial principal permeable. Material de sutura y engrosamiento pleuro-parenquimatoso apical izquierdo, de aspecto residual postquirúrgico. Pulmones sin imágenes de condensación. Nódulo pulmonar sólido de 6 mm en el segmento basal lateral del lóbulo inferior derecho (imagen 226), sin cambios. Superficies pleurales y pericardio sin alteraciones. Corazón de tamaño normal. Grandes vasos mediastínicos de trayecto y calibre normales. No se observa linfonodos mediastínicos aumentados de tamaño. Esqueleto torácico sin lesiones traumáticas agudas ni infiltrativas evidentes. Exostosis del sexto arco costal anterior izquierdo. Reservorio de quimioterapia en la región pectoral derecha con extremo distal en aurícula derecha.

Impresión:
Nódulo pulmonar del lóbulo inferior derecho sin cambios.